TOMOGRAFÍA COMPUTADA DE TÓRAX
HALLAZGOS: Árbol tráqueo-bronquial principal permeable. En el tercio superior, se observa un divertículo traqueal. Grandes vasos mediastínicos de trayecto y calibre normal. Calcificaciones parietales aorticas Pulmones bien insuflados, sin imágenes de condensación. Opacidades en vidrio esmerilado peri bronquiales bilaterales y con distribucion en mosaico en las bases. Nódulo pulmonar de 10 mm ubicado en segmento posterior de LSD. Nódulo pulmonar de 7 mm en el segmento apical del LSD. Ambos con calcificación periférica. Nódulo de 8 mm en el segmento basal anteromedial del lóbulo inferior izquierdo. Pequeños nódulos pulmonares calcificados bilaterales, no mayores de 2 a 3 mm de diámetro. Se observan placas pleurales calcificadas bilaterales, con compromiso de la pleural diafragmática a izquierda. Quiste de 16 mm de diámetro mayor con contenido aéreo en el segmento basal lateral del lóbulo inferior derecho. No se observa derrame pleural. No se observa linfonodos mediastínicos aumentados de tamaño. Corazón aumentado de tamaño. Calcificaciones en arterias coronarias. Quiste del tercio superior del riñón derecho.
IMPRESIÓN: Nodulos pulmonares bilaterales. Placas pleurales calcificadas compatibles con enfermedad pleural relacionada al asbesto. Enfermedad pulmonar difusa ¿toxicidad a drogas? Quiste simple renal derecho. Cardiomegalia.